Informe de TC de tórax

Hallazgos:
Árbol traqueobronquial principal permeable. Algunas bronquiectasias segmentarias y subsegmentarias anteriores en el LSD y, en menor medida, en el lóbulo superior izquierdo. Grandes vasos mediastínicos de trayecto y calibre normal. Ateromatosis aórtica calcificada, en origen de vasos supraorticos y en arterias coronarias. No se identifica nódulos pulmonares sospechosos ni focos de condensación. Pequeño nódulo calcificado en el lóbulo superior derecho, benigno. No se observa derrame pleural. No se observa adenopatías mediastínicas, hiliares ni axilares. Algunos linfonodos calcificados hiliares derechos. Corazón de tamaño normal. No se observa derrame pericárdico. Esqueleto torácico sin lesiones destructivas. Gruesas calcificaciones en el lóbulo hepático derecho.

Impresión:
Bronquiectasias en lóbulos superiores, mayor a derecha. Ateromatosis calcificada aórtica y de arterias coronarias.